INFORME DE TC DE TÓRAX
DESCRIPCIÓN DE HALLAZGOS: Vía aérea principal permeable. Aislada bronquiolectasia en segmento apical de LSD. Bandas pleuroparenquimatosas apicales bilaterales de aspecto cicatricial. No se observa imágenes de condensación Nódulo sólido de 4 mm (imagen 53) en segmento apicoposterior del LSI, adosado a la pleura, con características de linfonodo típico. Nódulos sólidos de 3 mm (imágenes 62, 74) en segmento apical de LSD. Superficies pleurales y pericardio sin alteraciones. Corazón de tamaño normal. Placas cálcicas en vasos coronarios. Grandes vasos mediastínicos de trayecto y calibre normales. Ateromatosis cálcica de aorta ascendente, cayado, descendente y tronco braquiocefálico. Falta de representación de la vena yugular interna izquierda, lo que puede reflejar trombosis antigua no recanalizada. Adenopatía periaórtica baja de 8 mm. (Imagen de 289). Esqueleto torácico sin lesiones infiltrativas ni traumáticas evidentes. Espondilosis dorsal.
IMPRESIÓN: Pequeños nódulos pulmonares inespecíficos. Adenopatía periaórtica baja. Ateromatosis aortocoronaria y de vasos supraaórticos.